Descripción de hallazgos: Tráquea y bronquios principales permeables. Escasas secreciones en tráquea distal. No se identifican imágenes de condensación ni nódulos pulmonares sospechosos. Pericardio sin alteraciones. No se observa derrame pleural. Pequeños defectos de fusión diafragmática en el aspecto posterior de ambos hemitórax, con contenido adiposo, sin signos de complicación. Grandes vasos mediastínicos de calibre conservado. Corazón de tamaño normal. No se identifican linfonodos mediastínicos ni axilares aumentados de tamaño. Esqueleto torácico sin lesiones de aspecto infiltrativo ni destructivo evidentes. Pequeño nódulo mamario derecho de 10 mm.
Impresión diagnóstica: Estudio torácico sin evidencia de compromiso pulmonar intersticial. Nódulo mamario derecho, que puede ser mejor caracterizado con estudio dirigido.